Informe de TC de tórax
Descripción de hallazgos: Artefacto de movimiento respiratorio. Árbol traqueo-bronquial principal permeable. No han aparecido imágenes de condensación. Persisten las atelectasias de los segmentos basales posteriores y laterales, sin cambios significativos. Derrame pleural laminar izquierdo, de similar cuantía. Pericardio sin alteraciones. Corazón de tamaño normal. Grandes vasos mediastínicos permeables, de calibre conservado. No se identifican adenopatías mediastínicas. Catéter yugular derecho con extremo distal en aurícula derecha. Sonda de alimentación avanzada al abdomen. Resto sin cambios.
Impresión: Atelectasias bibasales, sin variaciones significativos con respecto a estudio previo. Similar derrame pleural laminar izquierdo.